Tomografía computada de tórax
Hallazgos: Arbol traqueobronquial principal permeable. Se observa un aumento del diámetro traqueal. Foco de ocupación del espacio aéreo periferico , de contorno espiculado con broncograma aéreo de 5.4 x 2.7 cm en el plano axial, de aspecto neoplásico , ubicado en segmento posterior del LSD. Imagen de partes blandas adyacente a la superficie mediastínica superior derecha de hasta 11 mm de grosor. En relación al foco se observa leve derrame loculado Opacidades lineales y reticulares de distribución difusa periférica con gradiente apicobasal asociado a bronquiectasias y bronquiolectasias por tracción, con leve panalización. Nódulo calcificado en segmento anterior del lóbulo superior izquierdo, además un nódulo cisural izquierdo de 7,4 mm. Tamaño cardíaco normal. Grandes vasos mediastínicos de trayecto y calibre conservado. Aorta ascendente mide 35 mm, descendente 24 y tronco de la arteria pulmonar 24 mm. Ateromatosis aórtica. Placa de ateroma con un trombo adherido de 5 mm en el cayado aórtico. Dilatación de arterias bronquiales. Se observan linfonodos mediastínicos aumentados de tamaño, traqueal inferior de 10,1 mm, carinal de 12 mm, traqueal superior de 10 mm, hiliar derecho. Parénquima tiroideo normal. Esqueleto óseo sin lesiones destructivas. Se identifica una lesión hipodensa de contornos bien definidos de densidad grasa en el espesor del músculo subescapular derecho de 39 mm compatible con lipoma. Tres imágenes quísticas en parénquima hepático, la mayor en el lóbulo hepático derecho de 5,5 mm. Vesícula de tamaño normal, en su interior se observan dos imágenes ovaladas de densidad cálcica en su periferia y en su interior hipodensas la mayor de 20 mm compatible con cálculos, además, un leve engrosamiento focal de pared vesicular.
Impresión: Masa y foco de ocupación del espacio aéreo en el LSD de aspecto neoplásico. Leve derrame pleural loculado. Adenopatías mediastínicas e hiliares. Enfermedad pulmonar intersticial fibrosa con patrón de posible UIP. Ateromatosis aórtica. Placa de ateroma con un pequeño trombo adherido en el cayado. Colelitiasis. Quistes hepático de aspecto simple.